Hallazgos:
Examen técnicamente adecuado, con buena opacificación de la arteria pulmonar y sus ramas. No se observan defectos de llene en el árbol arterial pulmonar. Tronco de la arteria pulmonar de 28 mm de diámetro. Cámaras cardiacas de tamaño conservado, con relación VD/VI < 1. Grandes vasos mediastínicos sin alteraciones. Adenopatías prevasculares, paratraqueales bajas y en el hilio pulmonar derecho no confluentes, de hasta 16 mm. No observo derrame pleural ni pericárdico. Árbol traqueo-bronquial principal permeable. Leve engrosamiento y dilatación bronquial. Elevación del hemidiafragma derecho. Disminución del volumen pulmonar derecho asociado a engrosamiento liso del intersticio septal de predominio superior y tenues opacidades en vidrio esmerilado, y consolidación periférica. Atelectasias subsegmentarias bibasales y pequeño foco retráctil de consolidación periférico en la língula. Algunas imágenes cistoideas que pueden corresponder a mínimo enfisema centroacinar y paraseptal. Nódulo calcificado de 6 mm en el segmento lateral del lóbulo medio (imagen 135), de aspecto beningo. Esqueleto torácico sin lesiones traumáticas ni infiltrativas evidentes.

Impresión:
Examen sin evidencias de tromboembolismo pulmonar. Engrosamiento septal liso asimétrico, de predominio derecho. Considerar entre los diagnósticos diferenciales cuadro inflamatorio - Infeccioso, y linfangitis carcinomatosa. Adenopatías mediastínicas y en hilio pulmonar derecho.